Informe de TC de tórax
Descripción de hallazgos: Vía aérea principal permeable, con algunas secreciones traqueales. Tenue engrosamiento branquial difuso. Pulmones adecuadamente insuflados. Pequeños nódulos pulmonares de hasta 4 mm , algunos subpleurales, indeterminados. No se observan focos de condensación. Superficies pleurales y pericardio sin alteraciones. Grandes vasos mediastínicos de calibre conservado. Corazón de tamaño normal. Ateromatosis coronaria. No se observan linfonodos mediastínicos aumentados de tamaño. No se observan lesiones óseas destructivas en el esqueleto torácico.
Impresión diagnóstica: Sin evidencia de enfermedad pulmonar difusa. Pequeños nódulos pulmonares inespecíficos.